TC de tórax

Hallazgos:
Arbol traqueo bronquial principal permeable. En el segmento superior del lobulo inferior derecho se observa un nódulo bien delimitado de 26 mm, que en las fases contrastadas presenta una atenuación de 22 UH, sugerente de un centro necrótico. Areas de reticulado, asociado a vidrio esmerilado en los lóbulos inferiores, de predominio izquierdo. Ascenso del hemidiafragma izquierdo. No se observa derrame pleural ni neumotórax. Material quirúrgico adyacente al origen de la arteria subclavia derecha. Adenopatías mediastínicas supraclavicular derecha (Grupo 1), paratraqueales superior izquierda (2L) e inferiores bilaterales (Grupo 4), subaórticas (Grupo 5), hilares bilaterales (Grupo 10) y periaórticas (grupo 6), estas últimas se extienden al lóbulo superior izquierdo en sus segmentos superiores, conformado una lesión mal delimitada, con retracción del parénquima adyacente, por desplazamiento anterior de la cisura mayor y compromiso de los bronquios subsegmentarios apicoposteriores, en relación a cambios quirúrgicos previos en esta zona. Las adenopatías presentan un centro hipodenso, con un realce discreto periférico, sugerentes de necrosis. Nódulo tiroídeo derecho de 10 mm, con una lesión central, posiblemente calcificada. Grandes vasos mediastínicos de calibre normal, la aorta ascendente mide 32 mm y el tronco de la arteria pulmonar 28 mm. Corazón de tamaño normal. Leve derrame pericárdico. Esqueleto torácico, sin lesiones {oseas significativas.

Impresión:
Examen sin hallazgos sugerentes de un proceso infeccioso en el tórax. Nódulo pulmonar derecho y adenopatías mediastínicas de aspecto metástasico, en relación a su patología de base. Leve derrame pericárdico. Nódulo tiroídeo derecho.